Hallazgos:
Árbol traqueo-bronquial principal permeable. Pulmones adecuadamente insuflados, sin imágenes de condensación ni nódulos sospechosos. Nódulo calcificado de hasta 3 mm en el segmento anterior del lóbulo superior izquierdo, de 3 mm (imagen 86) y en el segmento apicoposterior del mismo lóbulo (imágenes 65 y 126), de características benignas. Superficies pleurales y pericardio sin alteraciones. Corazón de tamaño normal. Grandes vasos mediastínicos de trayecto y calibre normales. No se observan linfonodos mediastínicos aumentados de tamaño. Esqueleto torácico sin evidencia de lesiones traumáticas ni destructivas. Cambios degenerativos multisegmentarios.

Impresión:
Examen sin evidencias de diseminación de primario conocido en el tórax. Nódulos calcificados benignos.